Hallazgos: Examen con buena opacificación de la arteria pulmonar y sus ramas, con artefacto de movimiento. En estas condiciones no se observan defectos de llene en el árbol arterial pulmonar compatibles con trombos. Tronco de la arteria pulmonar de 22 mm de diámetro. Resto de los grandes vasos mediastínicos permeables, de calibre normal. Cámaras cardiacas de tamaño conservado, con relación VD/VI < 1. No identifico derrame pericárdico significativo. No observo adenopatías mediastínicas. Derrame pleural izquierdo de severa cuantía, sin signos de loculación. Determina atelectasia completa del lóbulo inferior izquierdo y prácticamente total del lóbulo superior ipsilateral. Mide esmerilado de predominio en lóbulo inferior derecho que podría estar dado por hipoinsuflación. Tráquea y bronquios fuente permeables. Masa con densidad partes blandas que ocupa prácticamente todo el cuadrante superior izquierdo, no se identifica el bazo ni se delimita bien un plano de clivaje con el cuerpo gástrico. La masa engloba en parte el colon transverso, sin identificar angulo esplénico ni colon descendente y desplazada en general las estructuras abdominales a la derecha y posterior.
Impresión diagnóstica: Examen sin evidencia de tromboembolismo pulmonar. Severo derrame pleural izquierdo sin signos de loculación con atelectasia pasiva secundaria de practicamente la totalidad del pulmon izquierdo. Masa con densidad partes blandas parcialmente caracterizable en este estudio localizada en cuadrante de inferior derecho.